Tomografía computada de tórax

Hallazgos:
Árbol traqueo bronquial principal de calibre normal y permeable. Volúmenes pulmonares conservados., no se observa imágenes de condensación. Nódulo pulmonar de 3 mm en el segmento basal posterior del lóbulo inferior izquierdo. No hay derrame pleural ni neumotórax. Corazón de tamaño normal, con escaso derrame pericárdico. Grandes vasos del mediastino de calibre normal. Catéter yugular izquierdo con extremo en vena cava superior.

Impresión:
Sin evidencias de neumonia. Derrame pericárdico laminar. Pequeño nódulo pulmonar izquierdo de naturaleza indeterminada.